Informe de TC de tórax

Hallazgos:
Árbol tráqueo-bronquial principal permeable. Grandes vasos mediastínicos de trayecto normal. La aorta ascendente mide 41 mm. Pulmones bien insuflados, sin imágenes de condensación. Se observan al menos 10 nódulos pulmonares. El de mayor tamaño a derecha se ubica en el lóbulo superior, mide 5 mm. y a izquierda en la língula y mide 7 mm. No se observa derrame pleural. No se observa linfonodos mediastínicos aumentados de tamaño. Adenopatías supraclaviculares izquierdas de hasta 13 mm de diámetro. Corazón de tamaño normal. Bocio con nódulo tiroídeo calcificado de 8mm a derecha

Impresión:
Nódulos pulmonares bilaterales, sugerente de implantes secundarios. Adenopatías supraclaviculares izquierdas. Bocio como hallazgo incidental.